Informe de TC de tórax

Hallazgos:
Examen técnicamente adecuado, con buena opacificación de la arteria pulmonar y sus ramas. No se observan defectos de llene compatibles con trombos. Tronco de la arteria pulmonar de calibre normal (19 mm de diámetro). Corazón de tamaño normal. Relación VD/VI menor a 1. Aorta y vasos supraaórticos sin alteraciones. No se observan linfonodos mediastínicos aumentados de tamaño. Pequeñas adenopatías hiliares bilaterales. Superficies pleurales y pericardio sin alteraciones. Árbol traqueo-bronquial principal permeable. Pulmones bien insuflados, sin imágenes de condensación ni nódulos. En el parénquima pulmonar se observa imágenes den vidrio esmerilado con mayor predominio hacia ambas bases pulmonares. Esqueleto torácico sin lesiones.

Impresión:
Examen sin evidencias de tromboembolismo pulmonar. Enfemedad pulmonar difusa con atenuación en vidrio esmerilado, inespecífico. Si se asocia a un cuadro sugerente de infección, considerar posibilidad de germen oportunista (neumonia viral, P. jiroveci).